Hallazgos: Arbol tráqueo bronquial principal permeable. Pulmones adecuadamente insuflados. No se observan focos de condensación. Persiste nódulo en el segmento ápico posterior del lóbulo superior izquierdo de 4 mm. (imagen 34), sin cambios. Opacidades en vidrio esmerilado en el segmento apical del lóbulo superior derecho, sin variaciones. Superficies pleurales sin alteraciones. Corazón de tamaño normal. Pericardio sin alteraciones. Grandes vasos mediastínicos de trayecto y calibre conservados. Placa de ateroma calcificadas en el arco aórtico, tronco supraaórtico y coronarias. No se identifican linfonodos mediastínicos aumentados de tamaño. Posición escoliótica de la columna dorso-lumbar en decúbito de convexidad a derecha. Cambios degenerativos multisegmentarios de la columna dorsal.
Impresión: Nódulo pulmonar apical izquierdo, sin cambios significativos respecto a estudio previo. Opacidades nodulares en vidrio esmerilado apicales derechas sin cambios significativos. Se sugiere control anual.